Tomografía computada de tórax
Descripción de hallazgos: Las lesiones nodulares pulmonares no han variado de tamaño. Las adenopatías hiliares derechas no han variado significativamente de tamaño. La adenopatías hiliar derecha ha aumentado de tamaño de 1,4 mm a 1,8 mm. Los focos de relleno alveolar sugerentes de un cuadro infeccioso en TAC previo han desaparecido o disminuido de tamaño, sin embargo han aparecido focos nuevos en otras localizaciones. El árbol traqueobronquial principal se observa permeable. Linfonodos mediastínicos sin alteraciones. Ateromatosis cálcica aórtica y de arterias coronarias. Cámaras cardiacas de tamaño normal. No se observa derrame pericárdico. Catéter de quimioterapia con su extremo distal en vena cava superior. Tronco venoso braquiocefálico izquierdo.
Impresión: Nódulos pulmonares metastásicos estables en tamaño. Discreto aumento de tamaño de la adenopatía hiliar izquierda. Focos de relleno alveolar posiblemente de naturaleza infecciosa.